TC de tórax
Descripción de hallazgos: Artefactos de movimiento respiratorio que limita valoración del parénquima pulmonar. Se logra adecuada opacificacion de arteria pulmonares y sus ramas principales no identificando defectos de llene sugerentes de trombos. El tronco de la arteria pulmonar mide 26 mm. La relacion VD/VI es menor a 1. Árbol tráqueo-bronquial principal permeable. Grandes vasos mediastínicos de trayecto y calibre normal. Fenómenos hipoventilatorios bibasales. Leve derrame pleural derecho. No se observa linfonodos mediastínicos aumentados de tamaño. Corazón de tamaño normal. Hipercifosis dorsal.
Impresión diagnóstica: Examen negativo para tromboembolismo pumonar. Atelectasias bibasales.